Hallazgos:
Árbol traqueo-bronquial principal permeable. Parénquima pulmonar de volumen y arquitectura conservados. En el lóbulo inferior izquierdo se observa un nódulo subpleural triangular de 3 mm (imagen 180) con características de un posible linfonodo. Superficies pleurales y pericardio sin alteraciones. Corazón de tamaño normal. Grandes vasos mediastínicos de trayecto y calibre normales. Como variante se observa origen conjunto de arteria innominada y carótida izquierda desde el arco aórtico. No se observan linfonodos mediastínicos mayores de 10 mm. Esqueleto torácico sin lesiones traumáticas ni infiltrativas.

Impresión:
Estudio sin evidencia de diseminación torácica. Pequeño nódulo pulmonar de aspecto benigno (posible linfonodo)